INFORME DE TC DE TÓRAX
HALLAZGOS: Árbol traqueo bronquial principal permeable. Pulmones adecuadamente insuflados, sin imágenes de condensación. Se observan algunas atelectasias subsegmentarias en el lóbulo medio e inferior izquierdo. Se observa enfisema centrolobular de predominio en segmentos superiores bilaterales. En el segmento posterior del lóbulo superior derecho se observa nódulo de 4 mm de eje máximo (im 56) de aspecto benigno y otro parcialmente calcificado en este mismo lóbulo (imagen 64). Superficies pleurales y pericardio sin alteraciones. Corazón de tamaño normal. Grandes vasos mediastínicos de trayecto y calibre normales. Calcificaciones parietales del arco aórtico y aorta descendente. No se observa linfonodos mediastínicos aumentados de tamaño. Signos de artrosis leve articulación glenohumeral derecha.
IMPRESIÓN: Sin evidencias de diseminación torácica. Enfisema centrilobular.